Descripción de hallazgos: Vía aérea central permeable. Pulmones poco insuflados, presentando engrosamiento difuso de los septos interlobulillares, liso. En la región central del lóbulo superior izquierdo, adyacente al bronquio apicoposterior se observa un nódulo pulmonar con pequeñas calcificaciones excéntricas, sólido, con un diámetro de 17 mm (imagen 99). Trazas de enfisema pulmonar. Aorta torácica elongada, tortuosa, con ateroma severo caracterizado por placas de superficie marcadamente irregular que comprometen el segmento descendente. En la porción visible los troncos supraaórticos se presentan permeables, tortuosos, con ateroma no complicado. Vía venosa central por yugular derecha con extremo a nivel de la vena cava superior. Corazón de tamaño aumentado, presentando hipertrofia septal e imagen sugerente de aneurisma apical. Calcificación leve de arterias coronarias. Arteria pulmonar de calibre normal, permeable. Esófago torácico levemente aumentado de calibre, no dilatado. Se aprecia una voluminosa hernia hiatal con un saco de 16 cm lateralizado a izquierda, que contiene la unión gastro esofágica, la pared del estómago, y el ángulo esplénico del colon. Mínimo derrame pleural. Cambios degenerativos disco vertebrales dorsales.
Impresión diagnóstica: Nódulo pulmonar de lóbulo superior izquierdo, por su tamaño es sospechoso de una lesión neoplásica. Signos de congestión pulmonar, mínimo derrame pleural. Cardiomegalia, hipertrofia del VI y aparente aneurisma apical. Incipiente esclerosis cálcica de la válvula aórtica. Calcificación leve de la válvula aórtica. Ateromatosis acentuada de la aorta torácica con placas de alto riesgo en segmento descendente. Voluminosa hernia hiatal mixta. Mínimo enfisema.